Descripción de hallazgos: Examen con artefacto de movimiento respiratorio. Buena opacificación de la arteria pulmonar y sus ramas hasta el nivel subsegmentario proximal. No se observan defectos de llene en el árbol arterial pulmonar compatibles con trombos. Grandes vasos mediastínicos de trayecto y calibre normales. Tronco de la arteria pulmonar de 26 mm de diámetro. Cámaras cardiacas de tamaño conservado, con relación VD/VI < 1. Pericardio fino. Adenopatías paratraqueales inferiores derechas y subcarinales de hasta 14 mm, e hiliares bilaterales de hasta 11 mm.. No observe derrame pleural. Vía aérea central permeable. Traqueocele posterolateral derecho. Extensas opacidades en vidrio esmerilado que comprometen todos los segmentos pulmonares, de predominio periférico y asociado a engrosamiento septal dando aspecto de empedrado, así como a focos condensantes en porciones declives predominantes en lóbulos inferiores. Compromiso pulmonar estimado visualmente de aproximadamente un 80%. Banda fibrocicatricial apical derecha. Nódulos subpleurales poligonales derechos de hasta 8 mm. Secuelas de fracturas de los 5° al 7º arcos costales anteriores izquierdos. Lesión exofítica renal derecha de 67 mm concordante con quiste visible en TC previo.
Impresión: Sin evidencia de tromboembolismo pulmonar. Neumonía multifocal con patrón sugerente de COVID-19. Cambios fibrocicatriciales apicales derechos. Adenopatías mediastinicas e hiliares de aspecto reactivo.